Hallazgos: Árbol traqueobronquial principal de calibre conservado y permeable. Existe una desviación hacia la derecha del tercio medio de la tráquea debido a compresión ejercida por la aorta . Se identifica áreas de enfisema paraseptal, asociado a panal, retículo intralobulillar y bonquioloectasias por tracción, de distribución subpleural y peribronco vascular. Nódulo de 6 mm en el segmento anterior del lóbulo superior derecho. Se observa otro nódulo también de 6 mm en el segmento basal posterior del lóbulo inferior izquierdo. No se observa derrame pleural ni neumotórax. Aorta torácica, tronco de la arteria pulmonar y troncos arteriales supraaórticos de calibres normales. Existen múltiples calcificaciones parietales en relación al arco aórtico y aorta descendente. Corazón de tamaño normal, no se identifica derrame pericárdico. No se observan adenopatías mediastínicas.
Impresión: Enfermedad pulmonar difusa, con elementos de fibrosis. Por su distribución peribronco vascular se sugiere considerar la posibilidad de alveolitis extrínseca. Dos nódulos pulmonares de naturaleza indeterminada. Ateromatosis cálcica aórtica.